TC de tórax
Hallazgos: Examen técnicamente adecuado, con buena opacificación de la arteria pulmonar y sus ramas. Defecto de llene en arteria del segmento posterior del lóbulo superior derecho, levemente dilatada. Tronco de la arteria pulmonar de calibre normal, mide 21 mm de diámetro. Cámaras cardíacas de tamaño conservado, con relación VD/VI < 1. Pericardio sin alteraciones. Grandes vasos mediastínicos de calibre normal. No se observan adenopatías mediastínicas. No se aprecia derrame pleural. Vía aérea principal permeable. Opacidades en vidrio esmerilado basales posteriores de aspecto hipoinsuflatorio. No se identifica imágenes de condensación ni nódulos sospechosos. Esqueleto torácico sin lesiones destructivas. Resto sin cambios.
Impresión diagnóstica: Tromboembolismo pulmonar segmentario del lóbulo superior derecho, de aspecto reciente, sin signos de sobrecarga del ventrículo derecho. Resto del estudio sin cambios significativos.